Tomografía computada de tórax

Descripción de hallazgos:
Acentuado ascenso de la cupula frénica derecha. Atelectasia compresiva del lóbulo medio y de los segmentos basal anterior y lateral del lóbulo inferior derecho, secundario al ascenso diafragm{atico. Árbol tráqueo-bronquial principal permeable. Grandes vasos mediastínicos de trayecto y calibre normal. Calcificaciones parietales aórticas. No se observa derrame pleural. No se observa linfonodos mediastínicos aumentados de tamaño. Corazón de tamaño normal. Calcificaciones en arterias coronarias.

Impresión:
Ascenso de la cupula frénica derecha con atelectasia compresiva del lóbulo medio y segmentos basales del lóbulo inferior derecho. Ateromatosis calcica aortica y coronaria.